Tomografía computada de tórax
Hallazgos: Vía aérea principal permeable. Pequeñas bronquiolectasias periféricas en lóbulo medio. No se observa focos de condensación. Opacidad nodular focal en vidrio esmerilado con una pequeña imagen quística excéntrica, ubicada en el segmento apical del lóbulo superior derecho (imagen 109), de límites parcialmente definidos, que mide aproximadamente 19 mm. Otros nódulos pulmonares subsólidos de 8 mm en el segmento superior del lóbulo inferior izquierdo (imagen 221) y en el segmento apicoposterior de lóbulo superior izquierdo (imagen 140), de 6 mm. Nódulo sólido de 20 mm de límites bien definidos en el segmento superior del lóbulo inferior izquierdo. Leve enfisema pulmonar centrolobulillar. Bandas atelectásicas bibasales. No se observa derrame pleural. Grandes vasos mediastínicos permeables, con extensas placas de ateroma parcialmente calcificadas parietales aórticas y en el origen de los troncos supraaórticos. Corazón de tamaño normal. No se observa derrame pericárdico. Calcificaciones coronarias. Hernia hiatal por deslizamiento, con fondo gástrico ascendido al tórax. Tiroides aumentada de tamaño, con nódulos en el istmo y en el lóbulo izquierdo, el mayor de 23 mm. No se observa adenopatías mediastínicas. Linfonodos hiliares derechos levemente aumentados de tamaño hasta 7 mm. Aplastamiento de cuerpo vertebral T12. Imagen esclerótica de aspecto no agresivo en el cuerpo vertebral pedias. Secuelas de fracturas costales bilaterales.
Impresión: Nódulos pulmonares bilaterales sólido izquierdo y subsólidos bilaterales, de naturaleza indeterminada. Ateromatosis aortocoronaria. Bocio nodular. Hernia hiatal. Mínimo enfisema pulmonar.